TOMOGRAFÍA COMPUTADA DE TÓRAX
HALLAZGOS: Vía aérea principal permeable. No se observan imágenes de condensación ni nódulos sospechosos de malignidad. Superficies pleurales y pericardio sin alteraciones. Corazón de tamaño normal. Grandes vasos mediastínicos de calibre normal. El tronco de la arteria pulmonar mide 26 mm. No se identifican linfonodos mediastínicos ni axilares aumentados de tamaño. No se observan lesiones óseas traumáticas ni destructivas.
IMPRESIÓN DIAGNÓSTICA: Examen sin evidencia de diseminación de primario conocido.